Tomografía computada de tórax

Hallazgos:
Tráquea y bronquios principales permeables. No se observan imágenes de condensación ni nódulos sospechosos. Pequeño nódulo calcificado 3 mm paracisural izquierdo (imagen 137), benigno. Pericardio sin alteraciones. No se observa derrame pleural. Grandes vasos mediastínicos de calibre y trayecto conservados. Pequeñas placas calcificadas en arco de la aorta. Corazón de tamaño normal. No se observan linfonodos mediastínicos mayores de 10 mm. Esqueleto torácico sin lesiones de aspecto infiltrativo ni destructiva evidentes. Nódulo tiroideo derecho de 5 mm. En cortes visibles del abdomen se identifican adenopatías en hilio hepático y adyacentes a la curvatura menor del estómago. Imagen densa en parénquima hepático, no caracterizable en este estudio.

Impresión:
Examen sin evidencias de diseminación torácica. Leve ateromatosis aórtica.